Tomografía computada de tórax
Hallazgos. Tráquea y bronquios permeables. Leve engrosamiento bronquial bilateral. No se observan focos de condensación ni nódulos mayores de 3 mm. Banda atelectásicas subsegmentarias posteriores bilaterales. No se observan al derrame, engrosamiento pleural. Aorta torácica y arteria pulmonar de calibre conservado. Corazón de tamaño normal. Linfonodos mediastínicos levemente aumentados de tamaño. Linfonodos cervicales inferiores y axilares normales. Estructura ósea sin lesiones destructivas o infiltrativas.
Impresión diagnóstica: Linfonodos mediastínicos levemente aumentados de tamaño. Banda atelectásicas basales.